TC DE TÓRAX
HALLAZGOS: Examen técnicamente limitado por artefacto de movimiento, con adecuada opacificación de la arteria pulmonar y sus ramas. Defectos de llene en ramas segmentarias del lóbulo inferior derecho, sin cambios significativos. Tronco de la arteria pulmonar de calibre aumentado, mide hasta 38 mm de diámetro. Cámaras cardiacas aumentadas de tamaño en forma generalizada. Aorta de calibre y trayecto conservado, con placas ateromatosas calcificadas. Ateromatosis coronaria calcificada. No se observan linfonodos mediastínicos mayores de 10 mm de diámetro menor. Superficies pleurales y pericardio sin alteraciones. Árbol traqueo-bronquial principal permeable. Atelectasias lineales bibasales. No se observa focos de condensación ni nódulos sospechosos. Fracturas por aplastamiento de T7 y T10, sin cambios.
IMPRESIÓN: Control de TEP con compromiso de las ramas para el lóbulo inferior derecho en similar extensión respecto a estudio previo. Cardiomegalia asociado a aumento de calibre de arteria pulmonar sugerente de hipertensión pulmonar, sin cambios. Ateromatosis aorto-coronaria. Atelectasias lineales bibasales. Fracturas por aplastamiento de T7 y T10, sin cambios.